TC de tórax
Hallazgos: Árbol tráqueo-bronquial principal permeable. Pulmones bien insuflados, sin sombras de condensación Nódulo paracisural derecho de 2 mm y otro calcificado de 4 mm en ubicación apicoposterior izquierda. No se observa derrame pleural. Linfonodos mediastínicos de hasta 7 mm en localizaciones pretraqual y precarinal. Corazón de tamaño normal. Grandes vasos mediastínicos de trayecto y calibre normal.
Impresión diagnóstica: Sin evidencia de diseminación neoplásica intratorácica. Pequeños nódulos pulmonares de aspecto benigno.